Informe de TC de tórax
Hallazgos: En el territorio vascular pulmonar no se observan defectos de llene que sugieran trombos. El tronco de la arteria pulmonar mide 32 mm. Corazón de tamaño normal. La relación VD - VI es igual a 1. No se observan trombos intracavitarios. Aorta de trayecto y calibre conservado. Tubo traqueal a 14 mm de la carina. Engrosamiento bronquial y secreciones en el lóbulo inferior derecho. Ha disminuido las opacidades en vidrio esmerilado bilaterales correspondientes a hemorragia alveolar. Han aparecido opacidades nodulares mal definidas peribronquiales en el lóbulo inferior derecho, una atelectasia parcial del segmento posterior y tenues nódulos de centrolobulillares en los segmentos basales del lóbulo inferior izquierdo. Pequeña condensación posterior basal derecha. Mínimo derrame pleural izquierdo. Aorta de trayecto y calibre conservado con placas de ateroma parietales. Linfonodos mediastínicos aumentados de tamaño, sin variaciones. Esófago de grosor conservado. Estructura ósea sin lesiones.
Impresión: Examen sin evidencia de tromboembolismo pulmonar. Aumento de calibre de la arteria pulmonar. Adenopatías mediastínicas. Disminución de las opacidades de hemorragia alveolar. Aparición de signos inflamatorios de la vía aérea y peribronquiales en ambos lóbulos inferiores.